Tomografía computada de tórax
Descripción de hallazgos: Traquea y bronquios principales permeables y de calibre conservado. Discreto enfisema centrolobulillar más destacado en las regiones superiores de ambos pulmones. Pequeña opacidad nodular de 4 mm. en el segmento anterior del lóbulo superior derecho. Superficies pleurales normales. Grandes vasos de calibre normal. Arteria subclavia derecha aberrante como variante. El diámetro del origen de esta arteria es de 1,5 cm. Corazón de tamaño normal. No se observa linfonodos hiliares o mediastínicos aumentados de tamaño. Linfonodos traqueo bronquiales derechos calcificados. Engrosamiento nodular de la glándula suprarrenal izquierda de 2 cm. de diámetro, parcialmente evaluable. Pequeña hernia de Bochdalek bilateral con contenido adiposo.
Impresión: Leve enfisema pulmonar. Nódulo pulmonar derecho de aspecto tomográfico indeterminado. Pequeña hernia de Bochdalek. Engrosamiento nodular de la glándula suprarrenal izquierda. Considerar evaluación con Tomografía computada de Abdomen trifásica.